TOMOGRAFÍA COMPUTADA DE TÓRAX

HALLAZGOS:
Vía aérea central permeable. Cambios postquirúrgicos de lobectomía superior derecha y en el segmento basal anteromedial del LII. Se ha hecho evidente un nódulo sólido del segmento basal lateral del lóbulo inferior derecho (imagen 191), mide 22 x 18 mm. Nódulo sólido de 3 mm en el segmento superior del lóbulo inferior derecho (imagen 119), sin cambios. Nódulo sólido alargado de 5 mm en el segmento basal anterior del lóbulo inferior (imagen 187), sin cambios. Estabilidad de la tenue opacidad nodular alargada de 6 mm de diámetro mayor en el segmento inferior de la língula (imagen 163). Superficies pleurales sin alteraciones. Corazón de tamaño normal. Pericardio fino. Grandes vasos mediastínicos de trayecto y calibre normales. Calcificaciones coronarias. No se observa adenopatías mediastínicas, hiliares ni axilares. Reservorio de quimioterapia en el espesor del tejido celular subcutáneo en región pectoral izquierda con extremo distal en vena cava superior. Lesión osteolítica del cuerpo de la escápula derecha, con componente hipervascular de partes blandas que mide aproximadamente 45 x 34 x 29 mm, en los ejes transverso, cefalocaudal y anteroposterior respectivamente.

IMPRESIÓN:
Nódulo pulmonar del LID compatible con metástasis. Lesión osteolítica escapular derecha de aspecto agresivo con componente de partes blandas, compatible con metástasis. Resto sin cambios.